TC de tórax
Hallazgos: Traquea y bronquios principales permeables y de calibre conservado. Pequeño nódulo de 5 mm en el segmento anterior del lóbulo inferior derecho, alargado, de aspecto benigno. No se observan focos de condensación ni signos de enfermedad intersticial. Superficies pleurales sin alteración. Grandes vasos de configuración y calibre normal. Ateromatosis aórtica y de tronco supraaórticos. Ateromatosis de arterias coronarias. Corazón aumentado de tamaño principalmente a expensas de las cavidades derechas. Linfonodos hiliares y mediastínicos de tamaño normal. Esófago moderadamente distendido con gas y líquido en su interior, de pared fina. Glándulas suprarrenales sin alteraciones. Enfermedad degenerativa de columna dorsal.
Impresión diagnóstica: Pequeño nódulo pulmonar derecho de aspecto benigno. Cardiomegalia. Ateromatosis aórtica y de arterias coronarias. No se observaron hallazgos sugerentes de una enfermedad linfoproliferativa.